Tomografía computada de tórax
Hallazgos: Tráquea y árbol bronquial de calibre conservado y permeable. Parénquima pulmonar de estructura normal, sin focos de condensación. No se observan nódulos mayores de 3 mm. Banda atelectásica en la língula. No se observa derrame pleural. Grandes vasos de trayecto normal. La aorta ascendente mide 32 mm., y la descendente 24 mm. El tronco de la arteria pulmonar mide 30 mm. Corazón de tamaño normal. Pericardio sin alteraciones. Se observa prominente almohadilla grasa epi-pericárdica izquierda. Linfonodos mediastínicos, hiliares y parietales normales. Esqueleto torácico sin alteraciones.
Impresión: Banda atelectásica basal izquierda